Tomografía computada de tórax

Hallazgos:
Vía aérea principal permeable. Focos de relleno alveolar y en vidrio esmerilado, parcheados, de predominio peribroncovascular, y algunas subpleurales en ambos lóbulos inferiores, en lóbulo medio , língula y segmento anterior del LSD. No presentes en examen previo. Opacidades en banda, asociado a nódulos calcificados de aspecto cicatricial en LSI, sin cambios. Nódulo calcificado en lígula, sin cambios. No se observa derrame pleural ni neumotórax. No se observan linfonodos aumentados de tamaño. Leves cambios degenerativos de columna dorsal. No se aprecian lesiones óseas de aspecto agresivo. Grandes vasos mediastínicos de trayecto y calibre normales. Silueta cardiaca de tamaño normal.

Impresión:
Examen sin evidencia de diseminación intratorácica de su patología de base. Focos de relleno alveolar y en vidrio esmerilado peribroncovasculares y subpleurales, mas extensos que en estudio previo, los que han mostrado caracter migratorio en su evolucion, sugerente de Neumonía organizada (OP).